Tomografía computada de tórax
Descripción de hallazgos: Árbol tráqueo-bronquial principal permeable. Pulmones bien insuflados, sin imágenes de condensación. Nódulos pulmonares bilaterales, menores a 4 mm, el mayor de ellos en el lóbulo inferior derecho mide 3 mm (imagen 125). No se observan nódulos sopechosos. Discreto engrosamiento de las paredes bronquiales. Enfisema centrolobulillar bilateral de predominio hacia los lóbulos superiores con al menos dos quistes enfisematosos de 12 mm y 10 mm en el lóbulo superior derecho. Grandes vasos mediastínicos de trayecto y calibre normal. Placas de ateroma calcificado aorto-coronario. No se observa derrame pleural ni pericárdico. No se observa linfonodos mediastínicos aumentados de tamaño. Calcificación de 9 mm paracardiáca izquierda, posiblemente corresponde a un linfonodo, el cual tiene correlato con imagen visualizada en radiografía previa. Corazón de tamaño normal. Cambios degenerativos dorsales. Secuela de fractura en el cuarto arco costal izquierdo y formación de un puente óseo a nivel de la quinta y sexta costilla izquierda.
Impresión diagnóstica: Nódulos pulmonares bilaterales, de naturaleza indeterminada. Enfisema pulmonar. Ateromatosis aorto-coronaria.